Descripción de hallazgos:
Traquea y bronquios principales permeables. No observo focos de consolidación ni compromiso intersticial. Finas opacidades atelectásicas en la língula y ambos lóbulos superiores. Foco de fibrosis adyacente a un osteofito dorsal en el lóbulo inferior derecho. Corazón y vasos del mediastino de calibre y trayecto conservados. No observo adenopatías.

Impresión diagnóstica:
Finas bandas atelectásicas bilaterales.